TC de tórax

Hallazgos:
Defecto de llene en la rama para lóbulo inferior de arteria pulmonar derecha, que se extienden a todas las ramas segmentarias de dicho lóbulo. Además compromete el origen de la arteria interlobar obstruyéndola parcialmente. Se observan defectos de lleno parcial con ángulos obtusos con la pared de la rama de lóbulo inferior de la arteria pulmonar izquierda. Además se observa oclusión completa de rama lingular. Rama de arteria pulmonar de lóbulo inferior derecho mide 15 mm de diámetro. Rama de arteria pulmonar de lóbulo inferior izquierdo mide 12 mm de diámetro. Tronco de la arteria pulmonar mide 21 mm de diámetro. Cámaras cardíacas de tamaño conservado, con relación VD/VI < 1. Grandes vasos mediastínicos de trayecto conservado. Aorta torácica con múltiples placas ateromatosas. Vía aérea principal permeable. Se observa bulla apical derecha de 55 mm de diámetro. En el segmento basal lateral del lóbulo inferior izquierdo se observan condensaciones subpleurales rodeadas de halo de vidrio esmerilado, sugerente de hemorragia o infarto pulmonar. Tenues focos de vidrio esmerilado en língula. Engrosamiento pleural apical izquierdo. No se observa linfonodos mediastínicos mayores a 10 mm de diámetro. Esqueleto torácico sin lesiones traumáticas ni agresivas evidentes.

Impresión:
Signos de tromboembolismo pulmonar agudo sin signos de sobrecarga de cavidades derechas. Pequeño foco de vidrio esmerilado y condensación basal izquierda que podría corresponder a hemorragia o infarto. Ateromatosis aórtica. Bulla apical derecha.